Informe de TC de tórax
Hallazgos: Arbol tráqueo bronquial principal permeable. No se observan imágenes de condensación. Nódulo subpleural de 4 mm. en el LII, sin cambios. Bronquiectasias aisladas en el LSD, sin cambios. Placas pleurales calcificadas en pleura diafragmática y parietal bilateral, sin cambios respecto al examen anterior. No se observa derrame pleural. Corazón de tamaño normal. Grandes vasos mediastínicos de calibre y trayecto conservado. No se observan linfonodos mediastínicos aumentados de tamaño. Esqueleto torácico sin lesiones traumáticas. Hemangioma de cuerpo vertebral L1.
Impresión diagnóstica: Enfermedad pleural por asbesto, sin cambios. Bronquiectasias aisladas del LSD.